TOMOGRAFÍA COMPUTADA DE TÓRAX
HALLAZGOS: Árbol traqueo-bronquial principal permeable. No se observan focos de condensación. El nódulo del segmento medial del lóbulo medio (imagen 172), no presenta variaciones. Persiste opacidad nodular en la língula (imagen 237), sin cambios. No han aparecido nuevos nódulos pulmonares. Pequeñas nódulos calcificados, de carácter benigno, sin cambios. En el segmento anterior del lóbulo superior derecho se observan algunas densidades lineales, similares al estudio previo. Superficies pleurales y pericardio sin alteraciones. Corazón de tamaño normal. Grandes vasos mediastínicos de calibre y trayecto normales. Arteria vertebral izquierda nace del arco aórtico, como variante anatómica. Placas de ateromas complejas en el arco aórtico. Calcificaciones de origen de los vasos supraaórticos. No se identifican linfonodos mediastínicos aumentados de tamaño. Esqueleto torácico sin lesiones traumáticas ni infiltrativas evidentes. Reservorio de quimioterapia sobre músculo pectoral derecho, y su catéter con extremo distal en la aurícula derecha Pequeña hernia hiatal por deslizamiento, sin cambios.
IMPRESIÓN: Nódulo pulmonar del lóbulo medio, estable. Ateromatosis aórtica. Pequeña hernia hiatal.